HALLAZGOS: Árbol tráqueo-bronquial principal permeable. Pulmones bien insuflados. Opacidades irregulares periféricas en ambos ápices pulmonares de aspecto residual. Persiste nódulo sólido en el lóbulo inferior derecho, mide 3 mm. Nódulo calcificado de 2 mm en el segmento latero basal del lóbulo inferior izquierdo. Grandes vasos mediastínicos de trayecto y calibre normal. No se observa derrame pleural ni derrame pericárdico. No se observa linfonodos mediastínicos aumentados de tamaño. Corazón de tamaño normal. Esqueleto óseo sin alteraciones destructivas ni infiltrativas. Reservorio de quimioterapia sobreproyectado en el pectoral derecho con su catéter con su extremo distal a nivel de la vena cava superior.
IMPRESIÓN: Nódulo pulmonar en el lóbulo inferior derecho, de naturaleza indeterminada sin cambios significativos respecto al examen previo. Lesiones de aspecto residual en ambos ápices pulmonares.